TC de tórax
Hallazgos: Examen técnicamente adecuado, con buena opacificación de arteria pulmonar y sus ramas. No se observan defectos de llene el árbol arterial pulmonar, compatibles con trombos. Tronco de la arteria pulmonar mide 29 mm de diámetro. Cámaras cardiacas de tamaño conservado, con relación VD/VI, menor a 1. Tenue patrón reticular intra lobulillar basal bilateral, que puede estar dado por hipoinsuflación. No se observa condensación ni nódulos mayores a 4 mm. Pequeño engrosamiento pleural apical izquierdo de 3 mm y de 10 mm de largo, de carácter inespecífico. Pericardio sin alteraciones. Corazón de tamaño levemente aumentado. Placas ateromatosas calcificadas de ambas arterias coronarias. Árbol tráqueo bronquial principal permeable. Grandes vasos mediastínicos de calibre y trayecto conservado. Placas ateromatosas calcificadas parietales de aorta y vasos supra aórticos. No se observan linfonodos mediastínicos aumentados de tamaño. No se observa lesiones destructivas en el esqueleto torácico. Nódulo calcificado del lóbulo izquierdo tiroideo.
Impresión diagnóstica: Leve cardiomegalia. Ateromatosis aórtica, de vasos supra aórticos y de arterias coronarias. Engrosamiento pleural apical izquierdo, inespecífico. Nódulo tiroideo izquierdo calcificado.